Tomografía computada de tórax

Hallazgos:
Escasas imágenes de enfisema paraseptal en los lóbulos superiores. Se aprecia también algunas calcificaciones puntiformes en el parénquima pulmonar periférico. Areas de vidrio esmerilado en ambos pulmones de distribución central y periférica, escasas densidades centro lobulillares en ambos campos pulmonares. No se observa panalización . En algunas zonas el vidrio esmerilado se asocia a retículo intralobulillar y algunas bronquiolectasias por tracción aisladas. Nodulo calcificado de 3 mm de diámetro en el lóbulo superior derecho. Nódulo calcificado en el segmento basal lateral del lóbulo inferior derecho. En el segmento basal anterior del lóbulo inferior derecho se identifica un nódulo de 7 mm. Nódulo suprarrenal izquierdo sin variaciones.

Impresión:
Enfermedad pulmonar difusa con predominio de vidrio esmerilado, compatible con NSIP. Otra posibilidad es una enfermedad pulmonar relacionada al tabaco por la presencia de densidades centro lobulillares y la co-existencia de enfisema paraseptal. Pequeño nódulo de naturaleza indeterminada en lóbulo inferior derecho sin cambios.